TC DE TÓRAX
HALLAZGOS: Vía aérea central permeable. Engrosamiento de las paredes bronquiales bilateral, mayor en los lóbulos inferiores. No se observan imágenes de condensación. Densidades nodulares de distribución peribroncovascular agrupadas en el segmento basal lateral del LID. Bandas atelectásicas en los lóbulos inferiores. No se observa derrame pleural ni neumotórax. Grandes vasos mediastínicos de calibre conservado, con placas de ateroma calcificadas parietales aórticas y en troncos supraaórticos. Corazón de tamaño normal. Linfonodos mediastínicos paratraqueales superiores e inferiores, prevasculares y periaórticos de hasta 10 mm en la región paratraqueal inferior derecha. Linfonodos axilares bilaterales de hasta 14 mm.
IMPRESIÓN DIAGNÓSTICA: Imágenes compatibles con foco de bronquiolitis infecciosa en el LID. Adenopatías mediastínicas y axilares bilaterales posiblemente en contexto de enfermedad de base. Ateromatosis cálcica aórtica y de troncos supraaórticos.